TC de tórax
Hallazgos: Adecuado contraste de la arteria pulmonar hasta sus ramas subsegmentarias, de calibre conservado y sin imágenes endoluminales sugerentes de trombos. Arteria pulmonar con un diámetro de 23 mm a nivel del tronco. Aorta y vasos supraaórticos de calibre conservado y permeables. Tráquea y bronquios principales de calibre conservado y permeables. No se observan linfonodos mediastínicos aumentados de tamaño. Cavidades cardíacas sin alteraciones. Bandas lineales de aspecto atelectásico subsegmentario bibasal. Pequeño nódulo de 4 mm en e segmento de la língula. No se observan focos de condensación. No se observa derrame pleural ni neumotórax. Importante escoliosis dextroconvexa. Fracturas costales izquierdas consolidadas
Impresión diagnóstica: Examen negativo para tromboembolismo pulmonar. Pequeño nódulos pulmonar en el segmento de la língula de naturaleza indeterminada. Escoliosis severa dextroconvexa.